Hallazgos: Árbol traqueo-bronquial principal permeable. Engrosamiento bronquial, con algunas bronquiectasias cilíndricas de predominio en lóbulos superiores. Extenso enfisema centrolobulillar y paraseptal, con bulas de predominio en los lóbulos superiores. No se observa neumotórax. Ha aparecido una opacidad focal en el segmento posterior del LSD. No se observan nódulos sospechosos. Superficies pleurales y pericardio sin alteraciones. Corazón de tamaño normal. Calcificaciones coronarias. Grandes vasos mediastínicos de trayecto y calibre normales. Placas calcificadas aorticas. No se observa adenopatías mediastínicas ni hiliares. Esqueleto torácico sin lesiones traumáticas ni infiltrativas evidentes. Hígado de tamaño disminuido y superficie nodular, sin cambios. Esófago dilatado, de paredes irregulares, sin cambios.
Impresión: Enfisema buloso. Opacidad focal del LSD, inespecífica. Considerar origen inflamatorio. Ateromatosis cálcica aortica y calcificaciones coronarias.